Tomografía computada de tórax

Descripción de hallazgos:
Árbol traqueo-bronquial principal permeable. No se observan focos de condensación. Granuloma calcificado derecho. Nódulo sólido de 5 mm en el segmento basal posterior del lóbulo inferior izquierdo (imagen 214).. Opacidad nodular de 6 mm en el lóbulo inferior derecho (imagen 182) y otro en el lóbulo superior derecho de 3 mm (imagen 71). Superficies pleurales y pericardio sin alteraciones. Corazón de tamaño normal. Ateromatosis coronaria. Grandes vasos mediastínicos de calibre conservado. Placas mixtas en arco aórtico, aorta descendente y origen de vasos supraaórticos. Oclusión de la arteria subclavia izquierdo en su origen y oclusión del by-pass subclavio. Distal a la arteria vertebral izquierda la subclavia se observa permeable y de calibre conservado. Reservorio de quimioterapia pectoral derecho con extremo distal del catéter en vena cava superior. Linfonodos mediastínicos e hiliares de tamaño normal. No observo adenopatías axilares. Nódulo tiroideo derecho de 12 x 9 mm. Esqueleto torácico sin lesiones óseas de aspecto agresivo. Espondilosis dorsal.

Impresión:
Pequeños nódulos pulmonares inespecíficos. Oclusión de arteria subclavia izquierda con flujo colateral a través de la vertebral. Nódulo tiroideo derecho. Ateromatosis aortocoronaria.